Tomografía computada de tórax

Hallazgos:
Estudio limitado por artefacto de movimiento, que impide caracterizar adecuadamente ambas bases pulmonares. Tráquea y bronquios principales permeables, con engrosamiento difuso de las paredes bronquiales en forma bilateral. Múltiples opacidades nodulares en vidrio del lado de predominio en el lóbulo superior derecho e incontables nódulos centrolobulillares, algunos de ellos con configuración en "árbol en brote", de predominio en ambos lóbulos inferiores, donde tienden a condensarse, determinando dos focos bibasales. Opacidad en vidrio esmerilado asociado a discreto engrosamiento septal liso de ubicación apical derecha. No se observa derrame pleural. Corazón de tamaño normal. No se observa derrame pericárdico. Grandes vasos mediastínicos de trayecto normal. Tronco arteria pulmonar mide aproximadamente 33 mm de diámetro. Algún linfonodos mediastínicos y cervicales menores a 10 mm. Cambios degenerativos de la columna dorsolumbar.

Impresión diagnóstica:
Múltiples nódulos centrolobulillares bilaterales de predominio en ambos lóbulos inferiores, con focos de condensación bibasales, de aspecto inflamatorio - Infeccioso. Tronco de la arteria pulmonar aumentado de calibre.